TOMOGRAFÍA COMPUTADA DE TÓRAX
HALLAZGOS: Aumento del neumotórax bilateral, especialmente a izquierda, ambos de cuantía moderada. Drenaje pleural derecho con extremo distal en el aspecto anterosuperior y apical del espacio pleural. Disminución de tamaño de los focos de condensación periféricos en el lóbulo superior izquierdo. Pequeño foco de vidrio esmerilado en el lóbulo superior derecho, adyacente a el tubo pleural. Mayor dilatación bronquial en los lóbulos inferiores. No han aparecido nuevos focos de condensación. Aumento de tamaño de la bula subpleural lateral derecha. Mínimo derrame pleural derecho. Pérdida del espacio discal C6-C7, con aparición de lesiones erosivas en las plataformas vertebrales, que puede corresponder a espondilodiscitis y sería mejor caracterizado con RM con contraste. El resto del examen sin nuevos hallazgos significativos que consignar.